TC DE TÓRAX
HALLAZGOS: Árbol traqueo-bronquial principal permeable. Con leve engrosamiento bronquial y algunas bronquiectasias cilíndricas la más prominente en la língula. No se observa foco de condensación. Nódulos centrolobulillares en vidrio esmerilado de predominio en los segmentos posteriores. Atelectasia parcial del lóbulo inferior derecho asociado a moderado derrame pleural ipsilateral. Corazón aumentado de tamaño. Leve derrame pericárdico. Grandes vasos mediastínicos de trayecto y calibre normales. Ateromatosis aortocoronaria. No se observan linfonodos mediastínicos aumentados de tamaño, en ese estudio sin contraste. Fractura en dos segmentos en el arco posterior de la 9°, 10° y 11° costillas derechas, con fractura cabalgada en la 10° costilla. Fractura del arco posterior de la 8° y 12° costilla derecha. Marcapasos en el hemitórax izquierdo, con electrodo en VD.
IMPRESIÓN: Fracturas costales múltiples derechas, según descrito, constituyendo tórax volante. Derrame pleural derecho moderado asociado a atelectasia parcial del lóbulo inferior derecho. Signos de bronquiolitis infecciosa. Cardiomegalia. Leve cantidad de derrame pericárdico. Ateromatosis aortocoronaria.